Informe de TC de tórax

Hallazgos:
Tráquea permeable. Engrosamiento e irregularidad parietal de la vía aérea princiapl con predominio en la región subglótica y bronquio fuente izquierdo. Respeta la membrana posterior. Cambios postquirúrgicos de lobectomía superior izquierda, con clips quirúrgicos en el hilio. Múltiples nódulos calcificados en el lóbulo superior derecho y segmento superior del lóbulo inferior izquierdo, asociados a bandas densas de aspecto cicatricial en estos niveles. Mosaico de perfusión, asociado a pequeños nódulos centrolobulillares apicales derechos y en segmento superior del LII. No se observan imágenes de condensación. Superficies pleurales y pericardio sin alteraciones. Corazón de tamaño normal. Grandes vasos mediastínicos de trayecto y calibre normales. No se observan linfonodos mediastínicos aumentados de tamaño. Esqueleto torácico sin lesiones traumáticas ni infiltrativas evidentes.

Impresión diagnóstica:
Engrosamiento e irregularidad de la pared traqueal y del bronquio fuente izquierdo, compatible con diagnóstico de referencia. En el diagnóstico diferencial de engrosamiento y estenosis subglótica se debe considerar una Granulomatosis con poliangeitis (ex-Wegener). Múltiples granulomas calcificados asociados a cambios cicatriciales en lóbulos superiores. Signos sugerentes de bronquiolitis constrictiva.